TC de tórax
Hallazgos: Examen técnicamente adecuado, con buena opacificación de la arteria pulmonar y sus ramas. No se observan defectos de llene en el árbol arterial pulmonar compatibles con trombos. Tronco de la arteria pulmonar de 24 mm de diámetro. Cámaras cardiacas de tamaño conservado, con relación VD/VI < 1. Grandes vasos mediastínicos sin alteraciones. No se observan linfonodos mediastínicos aumentados de tamaño. Pericardio sin alteraciones. Leve derrame pleural bilateral, discreta mayor cuantía a derecha. Árbol traqueo-bronquial principal permeable. Severo enfisema centrolobulillar y paraseptal, con una bula de 50mm apical derecha. Nódulo espiculado basal posterior izquierdo de 12mm, sospechoso. Engrosamineto bronquial hacia ambos lóbulo inferiores, asociado a impactación mucosa y discreto relleno alveolar bilateral. A izquierda pequeña condensación subpleural basal posterior, ubicada en relación a impactación mucosa bronquial, en una extensión de 17mm. Esqueleto torácico sin lesiones.
Impresión: Examen sin evidencias de tromboembolismo pulmonar. Severo enfisema panlobulillar. Nódulo espiculado basal posterior izquierdo sospechoso. Enfermedad de la vía aérea en lóbulos inferiores, con engrosamiento bronquial, impactación mucosa y pequeñas condensaciones basales posteriores, que pueden estar en contexto inflamatorio -infeccioso. Leve derrame pleural bilateral.